Informe de TC de tórax

Antecedentes:
Control nódulo pulmonar. Tromboembolismo pulmonar tratado.

Descripción de hallazgos:
Tráquea y bronquios principales permeables. En tráquea proximal se observa un corto segmento con discreta diminución de su diámetro en el plano coronal, asociado a leve engrosamiento de los cartílagos traqueales. No se observa colapso de este segmento en espiración. El nódulo en vidrio esmerilado del lóbulo superior derecho (imagen 118) mide 6 mm de diámetro y no presenta cambios significativos con respecto a examen previo. Aumento de grosor difuso de la paredes bronquiales,, con escasas imágenes de impactación mucosa bronquial. No se observa foco de condensación. Densidades lineales periféricas en ambos lóbulos inferiores de aspecto cicatricial (coinciden con zonas de infarto pulmonar en relación a episodio de tromboembolia pulmonar año 2012). Corazón de tamaño normal. No se observa derrame pericárdico.

Impresión diagnóstica:
Nódulo pulmonar en vidrio esmerilado, estable en tamaño. Patología de la vía aérea caracterizada por engrosamiento parietal e imágenes de impactación mucosa bronquial. Lesiones de aspecto cicatricial en ambos lóbulos inferiores.